Tomografía computada de tórax
Hallazgos: Vía aérea principal permeable. Ascenso del hemidiafragma izquierdo. No se observa focos de condensación. Atelectasia parcial del lóbulo inferior izquierdo y atelectasias subsegmentarias en la língula. No se observa nódulos pulmonares sospechosos. No se identifica derrame pleural. Superficies pleurales lisas. Grandes vasos del mediastino permeables y de calibre normal, con algunas placas parcialmente calcificadas en la pared de la aorta y troncos supraaórticos. Corazón de tamaño normal. Calcificaciones en arterias coronarias. No se observa derrame pericárdico. Linfonodos mediastínicos de tamaño normal. No se identifica adenopatías hiliares ni axilares. Tiroides pequeña, con una pequeña imagen nodular hipodensa de 6 mm en el lóbulo izquierdo. Esqueleto torácico sin lesiones destructivas.
Impresión: Ascenso diafragmático izquierdo, que pudiera estar en contexto de parálisis diafragmática. Atelectasia parcial del lóbulo inferior izquierdo. Ateromatosis aortocoronaria y de troncos supraaórticos.